INFORME DE TC DE TÓRAX

HALLAZGOS:
Árbol traqueo-bronquial principal permeable. Foco de condensación que comprometen los segmentos apical y posterior del lóbulo superior derecho, con imágenes cavitadas, la mayor, de ubicación central de 44 mm de diámetro mayor con borde interno liso. Otros focos parcheados de condensación en lóbulo superior derecho, lóbulo medio (también cavitado), segmento basal anterior del lóbulo inferior derecho, língula y segmentos basales del lóbulo inferior izquierdo. Esto se acompaña de numerosos nódulos centrolobulillares, algunos cavitados y la mayoría con distribución en árbol en brote. No se observa nódulos sospechosos. Superficies pleurales y pericardio sin alteraciones. Corazón de tamaño normal. Grandes vasos mediastínicos de trayecto y calibre normales. Algunos linfonodos mediastínicos e hiliares a derecha, que no superan los 10 mm. Esqueleto torácico sin lesiones traumáticas ni destructivas evidentes.

IMPRESIÓN:
Focos de condensación cavitados y nódulos centrolobulillares bilaterales, compatibles con TBC activa.